Informe de TC de tórax

Hallazgos:
Traquea y bronquios principales permeables. Grandes vasos mediastínicos de calibre y trayecto normal. Pulmones sin imágenes de condensación. Nódulo sólido de 2 mm en el segmento basal antero-medial del lóbulo inferior izquierdo (imagen 127).Nódulo solido de 2 mm en el segmento basal posterior del lóbulo inferior izquierdo (imagen 129). Nodulo solido de 2 mm en el lóbulo superior izquierdo (imagen 110). Nodulo solido de 2 mm de diámetro en el segmento superior del lóbulo inferior derecho (imagen 110). No se observa derrame pleural. No se observan linfonodos mediastínicos aumentados de tamaño. Corazón de tamaño normal, sin derrame pericárdico.

Impresión:
Pequeños nódulos pulmonares de naturaleza indeterminada.